Informe de TC de tórax

Descripción de hallazgos:
Artefacto por movimiento respiratorio. Árbol tráqueo bronquial permeable con algunas secreciones traqueales. Engrosamiento de las paredes bronquiales, especialmente de los lóbulos inferiores. Bandas atelectasicas bibasales asociadas a opacidades en vidrio esmerilado, que pueden estar en el contexto de hipoinsuflacion. No se observa condensaciones ni nódulos mayores de 4 mm. Derrame pleural bilateral leve, de mayor cuantía a derecha. Moderado derrame pericárdico. Cardiomegalia con importante aumento de tamaño de las aurículas. Calcificaciones coronarias. Tronco de la arteria pulmonar de calibre mide 30 mm de diámetro. Calcificaciones parietales aórticas. Dilatación de la vena cava inferior y reflujo de medio de contraste hacia las venas suprahepáticas. No se observan linfonodos aumentados de tamaño. Menor calibre de la vena yugular interna izquierda distal hasta la confluencia yugulo - subclavia ipsilateral, ¿trombosis crónica?. Dispositivo marcapasos en zona pectoral derecha con su electrodo distal ubicado en ventrículo derecho. Esqueleto torácico sin lesiones destructivas. Signos de edema del tejido adiposo subcutáneo de la pared torácica.

Impresión diagnóstica:
Derrame pleural bilateral leve. Cardiomegalia y moderado derrame pericárdico. Ateromatosis cálcica aórtica.